Hallazgos: Árbol traqueo-bronquial principal permeable. No se observa imágenes de condensación ni nódulos sospechosos. Banda atelectásica en lóbulo inferior izquierdo, sin cambios. Superficies pleurales y pericardio sin alteraciones. Corazón de tamaño normal. Arteria pulmonar levemente aumentada de calibre (30 mm) y dilatación de arteria bronquial izquierda, sin cambios. Resto de grandes vasos mediastínicos de calibre y trayecto conservado. Placas ateroma parcialmente calcificadas en la aorta descendente. Persiste la imagen paracardíaca derecha hipodensa, homogénea, ubicada en relación a la grasa epicárdica, la que no ha presentado variaciones desde el estudio del 2014. Fractura por acuñamiento del cuerpo vertebral T11, sin compromiso del muro posterior, y sin masa de partes blandas asociado, no presente estudio previo. Espondilosis de la columna dorsal.
Impresión: Fractura por acuñamiento del cuerpo vertebral T11, no presente estudio previo. Por su aspecto parece corresponder a una fractura por insuficiencia, sin embargo por el antecedente pudiera ser útil evaluar con resonancia para descartar una lesión secundaria. Quiste pericárdico derecho, sin cambios. Aumento de calibre de la arteria pulmonar, similar cuantía en estudio previo.